TC DE TÓRAX
DESCRIPCIÓN DE HALLAZGOS: Vía aérea principal permeable, engrosamiento parietal bronquial difuso. Opacidad en banda periférica en el segmento lateral del lóbulo medio, de aproximadamente 23 mm, que no ha variado significativamente. No se observa condensaciones. Nódulo subpleural sólido de 10 mm en el segmento lateral del lóbulo medio (169), dos nódulos sólidos periféricos de 5 y 3 mm en el segmento basal posterior del lóbulo inferior izquierdo (184 y 205) y un nódulo sólido periférico de 8 mm en el segmento basal lateral del lóbulo inferior izquierdo (227). Los nódulos de los lóbulos inferiores no han variado respecto a imágenes de tórax inferior de tomografía de abdomen de marzo de 2020. Cisura accesoria en el lóbulo superior izquierdo, como variante anatómica. No se observa derrame pleural. Grandes vasos mediastínicos de calibre normal. Corazón de tamaño normal, no se observa derrame pericárdico. Pequeña hernia hiatal por deslizamiento. Nódulo hipodenso tiroideo izquierdo de 12 mm. Sin lesiones óseas de carácter agresivo. Disminución difusa de la densidad hepática, compatible con esteatosis. Imágenes hiperdensas redondeadas en el colédoco y conducto hepático derecho, asociadas a leve dilatación proximal, que pueden corresponder a cálculos. Divertículos en porciones visibles del colon, sin signos de complicación.
IMPRESIÓN DIAGNÓSTICA: Nódulos pulmonares bilaterales de naturaleza indeterminada. Opacidad pulmonar focal del lóbulo medio, inespecífica y sin cambios. Posible litiasis de vía biliar extrahepática, se sugiere complementar estudio con colangioRM. Hernia hiatal. Nódulo tiroideo izquierdo.